TOMOGRAFÍA COMPUTADA DE TÓRAX

HALLAZGOS:
Árbol tráqueo-bronquial principal permeable, con algunas secreciones a nivel de la tráquea. Grandes vasos mediastínicos de trayecto y calibre normal. Calcificaciones parietales en el arco aórtico y en la aorta descendente. Pulmones hipoinsuflados, con bronquiectasias por tracción, retículo intralobulillar y panal de abejas de predominio periférico y con gradiente craneo-caudal.insuflados, asociados a imágenes de condensación en segmentos basales. No se observa derrame pleural. Adenopatías pretraqueales y paraesofágicas de hasta 17mm Corazón de tamaño levemente aumentado..

IMPRESIÓN DIAGNÓSTICA:
Enfermedad intersticial difusa con elementos de fibrosis UIP asociado a focos de condensación pulmonar en ambos campos pulmonares. Adenopatías mediastínicas.